Hallazgos: Árbol traqueo-bronquial principal permeable. Múltiples focos de vidrio esmerilado redondeados de predominio periférico que comprometen todos los lóbulos pulmonares en forma bilateral, con mayor compromiso de los segmentos basales de ambos lóbulos inferiores, mayor a izquierda, asociado a engrosamiento septal liso en los segmentos posteriores de los lóbulos inferiores. Pequeño foco de condensación periférico en la língula. No se identifican nódulos pulmonares. Superficies pleurales y pericardio sin alteraciones. Corazón de tamaño normal. Grandes vasos mediastínicos de trayecto y calibre normales. No se observan linfonodos mediastínicos aumentados de tamaño. Esqueleto torácico sin lesiones. En el segmento visible del abdomen se observa esteatosis hepática.
Impresión diagnóstica: Compatible con neumonía bilateral multifocal, con patrón imagenológico concordante con neumopatía asociada a COVID-19. Esteatosis hepática.